TOMOGRAFÍA COMPUTADA DE TÓRAX

HALLAZGOS:
Árbol tráqueo bronquial principal permeable. No se observan condensaciones. Persiste nódulo pulmonar en el segmento posterior del lóbulo superior derecho. ( imagen 54). No se observan otros nódulos. No se observa derrame pleural. Grandes vasos de trayecto y calibre conservados. Pequeñas cálcicas en el arco aórtico. El tronco de la arteria pulmonar es de tamaño normal, mide 25 mm. Corazón de tamaño normal. No se observa derrame pericárdico. No se observan linfonodos mediastínicos aumentados de tamaño, ni adenopatías.

IMPRESIÓN DIAGNÓSTICA:
Estudio negativo para lesiones secundarias a su enfermedad de base. Pequeño nódulo sólido del lóbulo superior derecho sin cambios significativos. Ateromatosis aórtica.